TC de tórax

Hallazgos:
Pulmones poco insuflados. Árbol traqueo-bronquial principal permeable. Contenido mucoso con nivel líquido aéreo que ocluye el lumen para el lóbulo inferior derecho. Respecto a estudio previo se aprecia aumento del compromiso pulmonar caracterizado por engrosamiento septal tanto periferico como peribroncovascular, con áreas de atenuación en vidrio esmerilado asociadas a bronquiectasias cilíndricas y bronquiolectasias por tracción. Este patrón muestra predominio basal y no presenta panalización. Se han agregado focos de relleno alveolar, algunos nodulares y de distribución predominante peribroncovascular, más evidentes en ambos lóbulos superiores y lóbulo medio Quistes aéreos de 22 mm y 7 mm de diámetro en el lóbulo superior derecho, sin cambios significativos. No se observa nódulos sospechosos. Nódulos calcificados basales derechos. Corazón de tamaño normal. Al menos moderado derrame pericárdico, con un espesor de hasta 14 mm. Leve a moderado derrame pleural izquierdo y leve a derecha, con densidad líquida y sin signos de loculación. Dilatación del tronco arterial pulmonar, que mide 33 mm. Aorta torácica de calibre normal, con calcificaciones parietales en región sinusal, arco y aorta descendente. Calcificaciones en troncos vasculares supraaórticos, más gruesas en origen de arteria subclavia izquierda. Linfonodo paratraqueal inferior derecha de 12 mm, sin cambios. No se observan otros linfonodos mediastínicos ni hiliares aumentados de tamaño. Esqueleto torácico sin lesiones destructivas evidentes. Pequeña hernia hiatal por deslizamiento. Pequeños nódulos tiroideos hipodensos bilaterales.

Impresión diagnóstica:
Enfermedad pulmonar difusa fibrosante con patrón inconsistente para UIP, que muestra progresión respecto a estudio previo. Imágenes de relleno alveolar bilaterales, que pudieran ser de origen congestivo o secundarios a un proceso infeccioso inflamatorio agregado. Moderado derrame pericárdico. Derrame pleural bilateral, de leve a moderado a izquierda. Tapón mucoso en bronquio para el lóbulo inferior derecho. Dilatación del tronco de la arteria pulmonar, que puede traducir hipertensión pulmonar. Adenopatía mediastínica derecha, sin cambios. Ateromatosis cálcica aortica y de vasos supraaórticos. Pequeña hernia hiatal. Nódulos tiroideos.